TOMOGRAFÍA COMPUTADA DE TÓRAX
HALLAZGOS: Árbol tráqueo-bronquial principal permeable. No se observa focos de condensación ni nódulos mayores a 4 mm. No observo derrame pleural. Corazón de tamaño normal. Pericardio sin alteraciones. Grandes vasos mediastínicos de trayecto y calibre conservado. Ateromatosis aórtica, de vasos supraaórticos y coronaria. Reservorio de quimioterapia en región pectoral derecha cuyo extremo se insinúa en la aurícula derecha. No se observa lesiones óseas traumáticas ni destructivas en esqueleto torácico. Imágenes nodulares hiperdensas en el lóbulo tiroideo derecho .
IMPRESIÓN DIAGNÓSTICA: Control de Ca de colon, sin evidencias de diseminación intratorácica. Ateromatosis aórtica, de vasos supraaórticos y coronaria.